TOMOGRAFÍA COMPUTADA DE TÓRAX
ANTECEDENTES CLÍNICOS: Neoplasia mamaria.
HALLAZGOS: Tráquea y bronquios permeables. Leve enfisema pulmonar. No se observan focos de condensación o nódulos sospechosos. Leve reticulado subpleural anterior derecho secundario a radioterapia. Superficies pleurales normales. Aorta torácica y arteria pulmonar de calibre conservado. Corazón de tamaño normal. No se observan adenopatías mediastínicas o hiliares. Persisten las adenopatías cervicales inferiores izquierdas de similar tamaño que en estudio anterior, la mayor de ellas de 15 mm en el eje menor. Ganglios axilares sin cambios de morfología y tamaño, miden menos de 10 mm. Cambios quirúrgicos en la mama derecha. Estructura ósea sin lesiones destructivas o infiltrativas.
IMPRESIÓN: Adenopatías cervicales inferiores izquierdas sin cambios.